TC de tórax
Descripción de hallazgos: Árbol traqueo-bronquial principal permeable. De los segmentos superior y basal posterior y basal lateral del lóbulo inferior izquierdo se observan pequeños focos de relleno alveolar asociados a áreas de atenuación en vidrio esmerilado, engrosamiento peribronquial y algunos nódulos centrolobulillares. Atelectasias subsegmentarias en ambas bases. No se identifican nódulos sospechosos mayores de 3 mm. No se observa derrame pleural. Corazón de tamaño normal. Pericardio sin alteraciones. Calcificaciones coronarias. Grandes vasos mediastínicos de trayecto y calibre normales. Placas ateromatosas en el cayado aórtico. Linfonodos mediastínicos calcificados. Cambios degenerativos de la columna dorsal. En las porciones visibles del abdomen se observan algunas lesiones hepáticas hipodensas que se sugiere caracterizar de forma dirigida.
Impresión: Los cambios descritos en el lóbulo inferior izquierdo impresionan el contexto de bronquiolitis infecciosa. Ateromatosis aortocoronaria. Linfonodos mediastínicos calcificados, probablemente secuelares.